INFORME DE TC DE TÓRAX

ANTECEDENTES CLÍNICOS:
TVP. Obs tromboembolismo pulmonar.

HALLAZGOS:
Defectos de llene en el territorio vascular que comprometen las ramas principales superior, interlobar y segmentarias en el lóbulo superior e inferior derecho compatible con trombos agudos. Tronco de la arteria pulmonar normal mide 25 mm. Corazón de tamaño normal, sin signos sobrecarga derecha. Aorta de trayecto y calibre normal con algunas placas de ateroma parietales. Linfonodos mediastínicos e hiliares de tamaño normal. Esófago sin alteraciones. Tráquea y bronquios permeables de calibre conservado. Parénquima: Bandas atelectásicas subsegmentarias en la base derecha. Sin focos de condensación ni nódulos mayores de 5 mm. Pleura normal. Estructura ósea sin lesiones. Pared torácica sin hallazgos.

IMPRESIÓN:
Compatible con tromboembolismo pulmonar sin signos sobrecarga derecha.